Tomografía computada de tórax

Descripción de hallazgos:
Árbol traqueo-bronquial principal permeable. No se observa focos de condensación. El nódulo en vidrio esmerilado en el segmento apico-posterior del lóbulo superior derecho no es visible en este estudio. Persisten sin variaciones los nódulos paracisural derecho (imagen 196), los nódulos en vidrio esmerilado del segmento apico-posterior del LSI (imagen 90) y del segmento basal lateral del lóbulo inferior izquierdo (imagen 192), y el nódulo sólido del segmento basal anteromedial del lóbulo inferior izquierdo (imagen 257). No han aparecido nuevos nódulos. Superficies pleurales y pericárdica sin alteraciones. Corazón de tamaño normal. Grandes vasos mediastínicas de calibre y trayecto normales. No se observan linfonodos mediastínicos aumentado de tamaño. Esqueleto torácico sin lesiones traumáticas actuales ni infiltrativas evidentes.

Impresión:
Control de nódulos pulmonares bilaterales, estables.